Tomografía computada de tórax

Hallazgos:
Árbol traqueo bronquial principal permeable. Se observan dos pequeñas opacidades en vidrio esmerilado, en el segmento antero medial del lóbulo inferior derecho. Pequeñas bandas atelectásicas subsegmentarias en ambos campos pulmonares. No se observan nódulos pulmonares mayores a 4 mm. Superficies pleurales y pericardio sin alteraciones. Silueta cardiaca de tamaño normal. Grandes vasos mediastínicos de calibre y trayecto habitual. El tronco de la arteria pulmonar mide 22 mm, la aorta ascendente 33 mm y la aorta descendente 26 mm. Calcificaciones parietales en el arco aórtico y en algunas ramas supra aórticas. No se observa linfonodos mediastínicos aumentados de tamaño. No se observan lesiones óseas destructivas en el esqueleto torácico.

Impresión diagnóstica:
Pequeñas opacidades en vidrio esmerilado y bandas atelectasicas subsegmentarias. Ateromatosis aórtica.